TC de tórax
Descripción de hallazgos: Artefacto de movimiento. Adecuado contraste a nivel de arteria pulmonar y ramas principales. No se observa defectos de llene sugerentes de trombos. Arteria pulmonar de calibre normal, mide 25 mm en el tronco. Corazón de tamaño normal, sin desviación de septo y con relación VD/VI menor a 1. No se observa trombos intracavitarios en este estudio. Aorta de calibre normal con un trombo parcial adherido a su pared lateral a nivel del istmo. Árbol tráqueo-bronquial principal permeable. Opacidades en vidrio esmerilado y reticulares pulmonares bilaterales, asociadas a bronquiectasias y bronquiolectasias por tracción, de distribución en parche, con áreas de compromiso peribroncovascular y relativo respeto de las bases. No se observa panalización. Pequeños focos de relleno alveolar de predominio periférico y en lóbulos inferiores. No se observa derrame pleural ni neumotórax. Linfonodos mediastínicos e hiliares de hasta 9 mm.
Impresión: Examen sin evidencias de tromboembolismo pulmonar. Trombosis parcial del istmo aórtico. Signos de enfermedad pulmonar difusa con elementos de fibrosis con patrón inconsistente con UIP.